Informe de TC de tórax
Descripción de hallazgos: Vía aérea central permeable. No identifico focos de condensación ni nódulos sospechosos. No se observa derrame pleural, neumotórax . Corazón de tamaño normal, sin derrame pericárdico. Grandes vasos mediastínicos de trayecto y calibre normal. No se identifican adenopatías mediastínicas ni axilares. Esófago torácico poco distendido, de pared parcialmente evaluable con un posible defecto de su pared lateral izquierda de su tercio medio a nivel de T6, aproximadamente 18 mm caudal a la carina. No identifico cuerpos extraños evidentes. Leve neumomediastino, sin cambios inflamatorios en mediastino ni colecciones líquidas. Esqueleto óseo torácico sin lesiones óseas de aspecto agresivo.
Impresión: Signos de perforación del esófago torácico en su tercio medio asociado a leve neumomediastino y leve enfisema partes blandas del compartimento visceral, sin colecciones.